Tomografía computada de tórax

Hallazgos:
Árbol tráqueo-bronquial principal permeable. El bronquio lobar lingular presenta oclusión por material calcificado, y hay atelectasia distal, la que se ve levemente tumefacta y mal delimitada, con calcificaciones puntiformes. Enfisema centrolobulillar bilateral leve. Grandes vasos mediastínicos de trayecto y calibre normal. Adenopatías mediastínicas, de 11 y 17mm en su eje menor, de ubicación paratraqueal izquierda. A derecha, se observa pequeño nódulo calcificado de 2mm en el segmento lateral del lóbulo medio. No se observa derrame pleural. Corazón de tamaño normal.

Impresión:
Oclusión bronquial lingular con atelectasia distal, plantea diagnostico diferencial entre lesión neoplásica y atelectasia crónica posobstructiva, se sugiere estudio directo con broncoscopia. Adenopatías mediastínicas paratraqueales ipsilaterales.